Hallazgos: Tráquea y bronquios principales permeables. Se ha retirado tubo endotraqueal. No se observan focos de condensación. Se ha resuelto el derrame pleural. Nódulo sólido subpleural, de bordes lisos, de 7 mm de diámetro, localizado en el segmento basal posterior del lóbulo inferior izquierdo (Imagen 241), no visible en exámenes previos debido a atelectasia y derrame. No se observa derrame pericárdico. Corazón de tamaño normal. Calcificaciones en arterias coronarias. Grandes vasos mediastínicos permeables y de calibre conservado. Ateromatosis aórtica parcialmente calcificada y de troncos supraaórticos. Catéter venoso central con extremo distal en la unión cavoatrial. No se observan linfonodos aumentados de tamaño. Sonda de alimentación avanzada hacia abdomen. No se observan lesiones óseas traumáticas ni destructivas.
Impresión: Nódulo pulmonar del lóbulo inferior izquierdo, de naturaleza indeterminada. Ateromatosis aórtica y coronaria.